Informe de TC de tórax
Hallazgos: Tubo de traqueostomía con extremo distal a 20 mm de la carina, bien posicionado. Catéter venoso subclavio derecho, con extremo distal en vena innominada y catéter subclavio derecho con extremo distal en aurícula derecha. Dos sondas enterales, con extremos distales infradiafragmáticos. Árbol traqueo-bronquial principal permeable, con algunas secreciones en bronquio fuente izquierdo. Focos de condensación bibasales y peribroncovasculares, mayores a izquierda, de leve menor cuantía que en examen previo, asociado a elementos de fibrosis caracterizados por áreas de retículo subpleural, quistes y bronquiectasias por tracción, sin cambios. Ya no se identifica derrame pleural. Pericardio sin alteraciones. Corazón y vasos del mediastino de calibre y trayecto normal, con pequeñas placas de ateroma calcificadas marginales en aorta torácica, sin cambios. Algunos linfonodos mediastínicos calcificados. Ascenso de cúpula diagragmática derecha. Cambios degenerativos de columna dorsal, sin lesiones destructivas.
Impresión diagnóstica: Resolución del derrame pleural. Focos de condensación bibasales y peribroncovasculares, de predominio izquierdo, de menor cuantía. Enfermedad pulmonar intersticial con elementos de fibrosis, con patrón posible UIP, sin cambios.